INFORME DE TC DE TÓRAX

HALLAZGOS:
Tráquea y bronquios permeables. Leve derrame pleural bilateral simétrico. Condensación en ambos lóbulos inferiores asociado al derrame. Grandes vasos de trayecto y calibre normal. Corazón de tamaño normal. Pericardio sin alteraciones. Linfonodos hiliares y mediastínicos normales. Cambios quirúrgicos gástricos. Vía venosa con extremo en vena cava superior.

IMPRESIÓN:
Derrame pleural bilateral. Leve condensación en lóbulos inferiores asociado al derrame.